INFORME DE TC DE TÓRAX
HALLAZGOS: Examen técnicamente limitado por artefacto de movimiento. En estas condiciones, se observa el árbol traqueo-bronquial principal permeable, con tubo endotraqueal a 41 mm de la carina. Catéter yugular derecho con extremo distal en vena cava superior. Sonda enteral, con extremo distal en estómago. Extensos focos de relleno alveolar y vidrio esmerilado bilaterales, mayores a derecha, de predominio peribroncovascular y hacia los segmentos posteriores. Se asocian a engrosamiento bronquial. Atelectasias subsegmentarias bibasales. Leve enfisema pulmonar. Leve derrame pleural bilateral, mayor a derecha. Pericardio sin alteraciones. Corazón de tamaño normal. Grandes vasos mediastínicos de trayecto y calibre normales. El tronco de la arteria pulmonar mide 30 mm. Ateromatosis calcififcada de troncos supraaórticos. Linfonodos mediastínicos aumentados de tamaño, de aspecto reactivo. Esqueleto torácico sin lesiones traumáticas ni infiltrativas evidentes, con algunos cambios degenerativos. Nódulos tiroideos derechos, parcialmente calcificados.
IMPRESIÓN: Extensa alteración multifocal del parénquima pulmonar con relleno alveolar como patrón predominante, concordante con daño alveolar difuso. Leve enfisema pulmonar. Leve derrame pleural bilateral. Adenopatías mediastínicas, de aspecto reactivo. Nódulos tiroideos derechos.